TOMOGRAFÍA COMPUTADA DE TÓRAX
HALLAZGOS: Extensa masa sólida con realce heterogéneo y áreas quísticas que compromete la región cervical inferior derecha y el mediastino superior, mide aproximadamente 53 x 48 mm en su mayores dimensiones en el plano axial, aparentemente se origina de la pared del esófago, cuyo lumen proximal está colapsado, comprime e invade la tráquea superior, el cayado de la vena ácigos, la vena yugular interna derecha y la porción proximal de la vena subclavia derecha. Axial craneal, la vena yugular interna está trombosada. La vena cava superior se encuentra permeable. Bronquios fuentes permeables. Ocupación por contenido hipodenso de los bronquios segmentarios de los lóbulos inferiores. Extensos focos de condensación en los lóbulos inferiores, especialmente en las regiones mediales, mayor a izquierda. Atelectasia parcial del segmento medial del lóbulo medio. Algunas opacidades en vidrio esmerilado y de relleno alveolar periféricas en el lóbulo medio. Nódulos pulmonares bilaterales de distintos tamaños y distribución aleatoria, varios de ellos cavitados, de hasta 7 mm. Leve a moderado enfisema pulmonar paraseptal y centrolobulillar. Algunos nódulos pulmonares centrolobulillares mal definidos en los lóbulos superiores. No se observa derrame pleural. Engrosamiento pleuropulmonar apical bilateral. Corazón de tamaño normal. No se observa derrame pericárdico ni trombos intracavitarios. Adenopatías mediastínicas, las mayores en la región subcarinal de hasta 14 mm, con centro hipodenso. También se observa algunas adenopatías hiliares bilaterales y cervicales inferiores, estas últimas también de centro hipodenso a izquierda de hasta 20 mm. Nódulo hipodenso en el lóbulo tiroideo derecho de 6 mm. Lesión osteolítica de bordes escleróticos, de aspecto no agresivo la cabeza humeral derecha. No se observa lesiones óseas infiltrativas en el esqueleto torácico. Lesión focal hipodensa hepática de 30 mm en el segmento IV.
IMPRESIÓN: Masa cervical inferior y mediastínica superior derecha de aspecto neoplásico, aparentemente de origen esofágico, con las características descritas. Adenopatías cervicales inferiores, mediastínicas e hiliares bilaterales y nódulos pulmonares bilaterales compatibles con implantes secundarios. Focos de condensación en los lóbulos inferiores, con signos de obstrucción bronquial por secreciones, considerar neumonía aspirativa. Enfisema pulmonar. Trombosis venosa profunda yugular interna derecha.